TC de tórax

Descripción de hallazgos:
Tráquea y bronquios permeables. Parénquima pulmonar de estructura normal, sin focos de condensación ni nódulos. Leve engrosamiento bronquial. Grandes vasos de trayecto y calibre conservado. Escasas placas de calcio en la aorta ascendente y el cayado aórtico. Corazón aumentado de tamaño a expensas de las cavidades izquierdas. Linfonodos hiliares y mediastínicos normales.

Impresión:
Cardiomegalia. Leve ateromatosis cálcica de la aorta.